Hallazgos: Árbol tráqueo bronquial principal permeable. No se observa imágenes de condensación. Los nódulos sólidos ya conocidos de los segmentos superior del LII de 3mm (imagen 187), basal lateral de 3 y 4 mm (imagen 243 y 250 respectivamente) y en la língula de 2mm (imagen 183), no muestran cambios. Pequeño nódulo de 3 mm en segmento basal posterior izquierdo, tampoco muestra cambios. Nódulos adosados a las cisuras, con el aspecto de linfonodos intrapulmonares, sin variación. No han aparecido nuevos nódulos de carácter sospechoso. Superficies pleurales y pericardio sin alteraciones. Corazón de tamaño normal. Grandes vasos mediastínicos de trayecto y calibre normales. No se observa linfonodos mediastínicos de tamaño aumentado. Esqueleto torácico sin lesiones infiltrativas evidentes.
Impresión: Pequeños nódulos pulmonares, estables.